Informe de TC de tórax

Hallazgos:
Arbol traqueo- bronquial principal pemeable. Pulmones adecuadamente insuflados sin imágenes de condensación. Nódulo de 4 mm en la periferia del segmento lateral del lóbulo medio. Superficies pleurales y pericardio sin alteraciones. Corazón de tamaño normal. Grandes vasos mediastínicos de calibre y trayecto conservados. El tronco de la arteria pulmonar mide 25 mm. La aorta ascendente mide 32 mm y la descendete mide 26 mm. No se observan linfonodos mediastínicos aumentados de tamaño. Calcificación del disco intervertebral D9- D10.

Impresión:
Pequeño nodulo en lóbulo medio de aspecto indeterminado. Resto del examen sin hallazgos de sgnificado patológico.